Tomografía computada de tórax
Antecedentes: Enfermedad mitroaórtica, estudio preoperatorio.
Hallazgos: Vía aérea principal permeable. No se observa focos de condensación ni nódulos pulmonares sospechosos. No se observa derrame pleural. Grandes vasos mediastínicos de calibre conservado. Calcificaciones parietales en el arco aórtico y en la aorta descendente. No se observa compromiso ateromatoso significativo de la aorta ascendente. Corazón aumentado de tamaño, con crecimiento de las aurículas. Calcificaciones en el plano valvular aórtico y en el anillo mitral. La válvula aórtica tiene un score de calcio de 417 UA. Linfonodo paratraqueal inferior derecho de 11 mm, inespecífico. Linfonodos subaórticos calcificados. Esqueleto torácico sin lesiones destructivas. Pequeñas hernias diafragmáticas posteriores, con contenido adiposo, sin signos de complicación.
Impresión: Cardiomegalia. Ateromatosis aórtica.